Informe de TC de tórax
Hallazgos: Árbol traqueo bronquial principal permeable. Parénquima pulmonar, sin imágenes sugerentes de condensación. Pequeño nódulo pulmonar sólido de 6 mm en el segmento medial del lóbulo medio. Pequeños nódulos calcificados de 3 mm en el segmento posterior del lóbulo superior derecho y de 2 mm en el segmento apico posterior del lóbulo superior izquierdo, benignos. Mínimo enfisema centrolobulillar asilado en los lóbulos superiores. Corazón de tamaño normal. No se observa derrame pericárdico. Grandes vasos mediastínicos son de trayecto y calibre normales. No se observan linfonodos mediastínicos aumentados de tamaño. Tiroides de aspecto heterogéneo, con pequeña calcificación de 3 mm en el lóbulo tiroideo derecho. No se observa derrame pleural. Esqueleto torácico sin evidencias de lesión ósea destructiva. Algunos cambios degenerativos de la columna dorsal.
Impresión: Nódulo pulmonar derecho de aspecto indeterminado. Minimo enfisema centrolobulillar pulmonar aislado.